TC de tórax

Hallazgos:
Adecuada opacificación de la arteria pulmonar y de sus ramas principales, identificando un pequeño efecto de llene de una rama segmentaria língular, compatible con tromboembolismo. Corazón de tamaño normal, con adecuada relación de las cámaras ventriculares. Tronco de la arteria pulmonar mide 26 mm, de calibre normal. Árbol traqueo-bronquial principal permeable. Pulmones hipoinsuflados. Persisten sin variación significativas las extensas opacidades en vidrio esmerilado y focos de condensación bilaterales, sólo agregándose un foco de mayor tamaño basal posterior izquierdo. Ha aparecido leve derrame pleural bilateral. Pericardio sin alteraciones. Corazón de tamaño normal. Calcificaciones en el plano valvular aórtico. Ateromatosis aortocoronaria parcialmente calcificada. Adenopatías hiliares bilaterales y paratraqueales derechas de hasta 13 mm. Esqueleto torácico sin lesiones destructivas. Catéter venoso central izquierdo con extremo distal en aurícula derecha.

Impresión:
Tromboembolismo pulmonar agudo de rama subsegmentaria del pulmón izquierdo, sin signos de sobrecarga ventricular derecha. Persisten las extensas opacidades pulmonares bilaterales altamente sugerentes de neumonía covid19, que no han variado significativamente. Se han agregado leve derrame pleural bilateral. Adenopatías hiliares bilaterales y mediastínicas, posiblemente reactivas. Resto sin cambios.